Informe de TC de tórax

Hallazgos:
Árbol traqueo-bronquial principal permeable. No se observa imágenes de condensación ni nódulos pulmonares sospechosos. Superficies pleurales y pericardio sin alteraciones. Corazón de tamaño normal. Grandes vasos mediastínicos de calibre conservado. No se observan adenopatías hiliares. Pequeños linfonodos en relación al ligamento pulmonar de hasta 5 mm. Linfonodos axilares se observan aumentados de tamaño, con diámetros en su eje axial menor de hasta 20 mm, conservando su hilio graso habitual. Esqueleto torácico sin lesiones óseas de aspecto agresivo. Espondilosis dorsal.

Impresión:
Adenopatías axilares, inespecíficas.